TOMOGRAFÍA COMPUTADA DE TÓRAX

DESCRIPCIÓN DE HALLAZGOS:
Árbol traqueo bronquial principal sin alteraciones. No se observan imágenes de condensación. Pequeño nódulo calcificado de 3 mm de diámetro en segmento lingular. Mínimo enfisema pulmonar. Grandes vasos mediastínicos de trayecto y calibre conservado. No se observan linfonodos aumentados de tamaño. Corazón de tamaño normal. Superficies pleurales y pericárdica normales. No se observa derrame pleural. Esqueleto torácico sin alteraciones.

IMPRESIÓN:
Sin hallazgos significativos.